TC de tórax
Hallazgos: Arbol traqueo-bronquial principal permeable. Acentuada alteración difusa de la arquitectura pulmonar caracterizada por disminución de volumen, opacidad en vidrio esmerilado y reticulares con prominentes bronquiectasias por tracción, hay algunos lobulillos hiperlucidos que sugieren atrapamiento aéreo asociado. Las alteraciones se distribuyen en forma relativamente homogenea y tanto en lóbulos superiores como inferiores. Pequeños focos periféricos de consolidación en lóbulos superiores. Corazón de tamaño normal. No se observa derrame pericárdico. Arteria pulmonar dilatada a 38 mm. Linfonodo subaórtico aumentado de tamaño hasta 8 mm. No se observa derrame pleural. Esqueleto torácico sin lesiones óseas destructivas.
Impresión diagnóstica: Enfermedad pulmonar difusa fibrosa de patrón no consistente con UIP, considerar neumonia insterticial por hipersensibilidad en etapa crónica.